TC de tórax

Hallazgos:
Derrame pleural derecho de escasa cuantía. Bandas atelectásicas en el lóbulo medio y lóbulo inferior derecho. En el lóbulo inferior se asocia un pequeño foco de condensación periférico de base pleural en el segmento superior. Árbol traqueo bronquial principal permeable. Estructuras vasculares mediastínicas sin alteraciones. No se observa linfonodos mediastínicos aumentados de tamaño. Cámara cardiaca de tamaño normal. Imágenes densas en el lumen de la vesicula biliar, sugerentes de litiasis.

Impresión:
Colelitiasis.